Descripción de hallazgos: Árbol traqueo-bronquial. No se observa focos de condensación. Aumento de tamaño de los nódulos en el segmento anterior de lóbulo superior derecho, actualmente mide 5 mm (imagen 96), en examen previo medía 4 mm; el del segmento basal medial del lóbulo inferior derecho (imagen 232) actualmente miden 3 mm, en examen previo 2 mm. Cavitación de dos nódulos en el segmento anteromedial del lóbulo inferior izquierdo (imagen 163). Ha aparecido un nuevo nódulo sólido en el segmento basal lateral del lóbulo inferior izquierdo, mide 3 mm (imagen 197). El resto de los nódulos pulmonares bilaterales no presentan cambios. Cicatrices parenquimatosas en lóbulo superior derecho y en el lóbulo inferior derecho. No se observa derrame pleural. Corazón de tamaño normal. Superficie pericárdica sin alteraciones. Grandes vasos mediastínicos de trayecto y calibre conservados. Algunas placas de ateroma calcificadas en la aorta. No se observan adenopatías mediastínicas ni axilares. Secuela de fractura en el noveno arco costal derecho. En el esqueleto torácico no se observan lesiones óseas destructivas. Hernia hiatal.
Impresión: Nuevo nódulo sólido en el lóbulo inferior izquierdo y leve aumento de tamaño de los nódulos sólidos en el lóbulo superior derecho y en el lóbulo inferior derecho según lo descrito. Cavitación de dos nódulos sólidos en el lóbulo inferior izquierdo. La evolución y características de los nódulo son compatibles con nódulos reumatoideos. Ateromatosis aórtica. Resto del estudio sin cambios significativos.